TC DE TÓRAX

HALLAZGOS:
Vía aérea principal permeable. Persiste derrame pleural derecho de similar cuantía y distribución que en exámenes previos, con imágenes de tejido adiposo en su espesor. Fenómenos atelectásicos del lóbulo inferior ipsilateral Atelectasias subsegmentaria en el lóbulo inferior izquierdo. Tenues opacidades en vidrio esmerilado en los lóbulos superiores, inespecíficas, sin variaciones. Algunos nódulos pulmonares bilaterales de hasta 4 mm. No se observa neumotórax. Grandes vasos mediastínicos de calibre normal, con algunas placas de ateroma parietales calcificadas aórticas. Corazón de tamaño normal. Linfonodos mediastínicos e hiliares de tamaño normal. Barras y tornillo de fijación en cuerpos vertebrales dorsales T10 a T12. Aumento de volumen en las partes blandas adyacentes a la articulación esternoclavicular izquierda, persistiendo sus componentes superficial y mediastínico sin variaciones significativas de tamaño. Colelitiasis.

IMPRESIÓN:
Proceso inflamatorio de la articulación esternoclavicular izquierda compatible con artritis séptica, sin cambios. Leve a moderado derrame pleural derecho sin variaciones. Resto del estudio sin cambios.